Informe de TC de tórax

Descripción de hallazgos:
Artefacto de movimiento respiratorio en las bases, que limita la evaluación del estudio. Árbol traqueo-bronquial permeable. Enfisema pulmonar centrolobulillar confluente y paraseptal sustancial, con mayor compromiso de los lóbulos superiores, mayor a derecha. Focos de vidrio esmerilado principalmente en lóbulos medio e inferiores, de menor extensión. Se han agregado pequeños focos de condensación periféricos en lóbulos superiores el lóbulo medio, pero hay disminución del tamaño de los de los lóbulos inferiores. Esqueleto torácico sin lesiones traumáticas ni infiltrativas. Grandes vasos mediastínicos de trayecto y calibre normales. Calcificaciones en pared del arco aórtico. Se mantiene adenopatía paraaórtica de 12 mm. Superficies pleurales y pericardio sin alteraciones. PICCLINE izquierdo con extremo distal en vena cava superior y derecho con extremo distal en vena subclavia derecha. Sonda enteral avanzada a estómago. Tubo endotraqueal con extremo a 31 mm de la carina. Colecistolitiasis. Lesiones hipodensas corticales renales izquierdas de 20 y 13 mm, pueden corresponder a quistes.

Impresión:
Disminución de los focos de consolidación y de vidrio esmerilado bilaterales. Enfisema pulmonar avanzado. Adenopatía mediastínica izquierda. Colecistolitiasis.